TC de tórax

Descripción de hallazgos:
Árbol traqueo-bronquial principal permeable. Leve engrosamiento y calcificaciones parietales bronquiales difusas. No se observa focos de condensación ni nódulos. Algunas atelectasias subsegmentarias en ambas bases, ápices pulmonares y língula de similares características que en estudio previo. Muy tenue patrón de atenuación en mosaico bilateral, pudiera reflejar algún grado de enfermedad de la vía aérea. Quiste aéreo de pared fina de 11 mm en el segmento basal medial del lóbulo inferior derecho, inespecífico. No se observa derrame pleural ni pericárdico. Corazón de tamaño normal. Calcificaciones coronarias, en anillo mitral y en los velos aórticos. Grandes vasos mediastínicos de calibre y trayecto conservados. Ateromatosis en arco aórtico y troncos supraaórticos. Signos de trombosis venosa crónica yugular interna derecha, sin cambios. No se observa linfonodos mediastínicos aumentados de tamaño. Reservorio de quimioterapia pectoral derecho con extremo distal del catéter en vena cava superior. No se observan lesiones óseas destructivas.

Impresión:
Examen sin evidencias de diseminación torácica de primario conocido. Ateromatosis aortocoronaria y de vasos supraaórticos.